Informe de TC de tórax

Hallazgos:
Árbol traqueo-bronquial principal permeable. Leve engrosamiento difuso de las paredes bronquiales e impactaciones mucosas en la vía aérea distal. Pulmones sin imágenes de condensación ni nódulos de morfología sospechosa. Focos de vidrio esmerilado periféricos en el lóbulo inferior derecho, segmento apicoposterior de lóbulo superior izquierdo y, en menor medida, en el lóbulo inferior izquierdo. Superficies pleurales y pericardio sin alteraciones. Corazón de tamaño normal. Grandes vasos mediastínicos de trayecto y calibre normales. No se observa linfonodos mediastínicos aumentados de tamaño. Esqueleto torácico sin evidencia de lesiones traumáticas ni destructivas. Tejido de partes blandas paratraqueal derecho y pretraqueal, algo nodular, parcialmente delimitable, de aproximadamente 17 mm de espesor, que determina leve desplazamiento de la columna aérea hacia la izquierda.

Impresión:
Tejido de partes blandas paratraqueal derecho, sugerente de recidiva local de primario conocido. Focos de vidrio esmerilado bilaterales, que pueden ser de origen inflamatorio.